Hallazgos: Examen técnicamente adecuado, con buena opacificación de la arteria pulmonar y sus ramas. No se observan defectos de llene en el árbol arterial pulmonar compatibles con trombos. Tronco de la arteria pulmonar de 26 mm de diámetro. Cámaras cardiacas de tamaño aumentado, sin cambios significativos respecto a estudios previos. Extensas calcificaciones coronarias. Pericardio sin alteraciones Grandes vasos mediastínicos sin alteraciones. Ateromatosis aórtica y supraaórtica. No se observan linfonodos mediastínicos aumentados de tamaño. Persiste mínimo derrame pleural bilateral, de mayor a derecha. Árbol traqueo-bronquial principal permeable. Pulmones hipoinsuflados, con similar engrosamiento intersticial bilateral respecto estudio previo. Moderado ascenso del hemidiafragma derecho, con atelectasia parcial del lóbulo inferior ipsilateral y subsegmentario en lóbulo medio, que no han variado significativamente. Persisten además bandas atelectásicas subsegmentarias en lóbulo inferior izquierdo y língula. No han aparecido focos de condensación ni nódulos sospechosos. Resto del estudio sin cambios significativos que consignar.
Impresión: Examen sin evidencias de tromboembolismo pulmonar. Engrosamiento intersticial de aspecto congestivo sin cambios respecto estudio previo. Leve derrame pleural bilateral y atelectasias subsegmentarias, sin cambios. Cardiomegalia. Resto sin variación.